TC de tórax
Hallazgos: Árbol tráqueo-bronquial principal permeable. Grandes vasos mediastínicos de trayecto y calibre normal, con algunas calcificaciones en arco aórtico. Múltiples nódulos pulmonares bilaterales, algunos de base pleural, los mayores observados a derecha en el segmento apical del LSD, medial del lóbulo medio y superior del LID de 5,5, 6 Y 7 mm., los mayores a izquierda. Se identifican en el segmento superior y basal posterior del LII de 8 y 7mm. Respectivamente. Bandas atelectásicas bibasales. No se observa derrame pleural. Adenopatia yugular baja izquierda de 10 mm y prevascular de 8 mm. Corazón de tamaño normal. Leve aumento de calibre de la porción torácica del esófago. Nódulo tiroideo izquierdo de 8 mm.
Impresión: Múltiples nódulos pulmonares bilaterales, que pudieses corresponder a diseminación intra toráxico de patología de base.